Tomografía computada de tórax
Antecedentes clínicos: Estudio de EPOC. Neumonía.
Hallazgos: Artefacto por movimiento respiratorio y adquisición en espiración, que degrada la calidad del estudio. Leve ascenso diafragmático izquierdo. Vía aérea principal permeable. No se observa focos de condensación ni nódulos pulmonares sospechosos. Imagen quística pulmonar de 8 mm en el lóbulo inferior izquierdo, inespecífica. No se observa derrame pleural. Aorta descendente tortuosa, con una dilatación focal de hasta 33 mm a nivel de la vena pulmonar inferior izquierdo. Placas de ateroma calcificadas en aorta y troncos supraaórticos. Corazón de tamaño normal. Hipertrofia lipomatosa del septo interauricular. Calcificaciones coronarias. No se observa derrame pericárdico. Linfonodos mediastínicos de tamaño normal. No se observa adenopatías axilares. Aumento de tamaño difuso de la glándula tiroides, con un nódulo calcificado en el lóbulo derecho de 9 mm. Pequeña hernia hiatal por deslizamiento. Pequeña imágenes hiperdensas en el lumen vesicular, que pueden corresponder a cálculos. Acuñamiento de cuerpos vertebrales T11 y L1.
Impresión: Ateromatosis aortocoronaria y de troncos supraaórticos. Leve dilatación de aorta descendente. Bocio. Pequeña hernia hiatal por deslizamiento. Posible colelitiasis. Acuñamientos vertebrales dorsales y lumbares.